TC de tórax
Descripción de hallazgos: Árbol tráqueo-bronquial principal permeable. Grandes vasos mediastínicos de trayecto y calibre normal. Calcificaciones parietales en aorta ascendente y descendente. Pulmones bien insuflados, sin imágenes de condensación. Nódulo pulmonar de 2mm en la cisura mayor derecha. No se observa derrame pleural. No se observa linfonodos mediastínicos aumentados de tamaño. Linfonodo prevascular de 7 mm. Corazón de tamaño normal.
Impresión: Nódulo cisural derecho de aspecto benigno.